TC de tórax
Hallazgos: Se compara con tomografía computada previa del 31.12.2014. El derrame pleural derecho ha aumentado de tamaño y presenta bordes convexos sugerentes de loculación. Ha aparecido pequeño derrame pleural izquierdo de leve a moderada cuantía El foco de condensación del lóbulo superior derecho ha remitido casi completamente, sin embargo ha aparecido un pequeño foco en el segmento posterior de este lóbulo. En el segmento apicoposterior del lobulo superior izquierdo ha aparecido un foco de condensación nodular de 12 mm de diámetro y otro en vidrio esmerilado de 26 mm de diámetro. Otro foco ha aparecido en el lobulo inferior izquierdo. Ha disminuido la coleccion en relación al material de sutura en lobectomía media. El foco de condensación del lobulo inferior derecho no presenta cambios significativos. Tubo endotraqueal en posición adecuada. Bronquios principales permeables.